Informe de TC de tórax
Hallazgos: Árbol traqueo-bronquial principal permeable. Bronquio lobar inferior izquierdo ocupado por material mucoso, lo que no era evidente en estudio previo. En este control han desaparecido las opacidades en vidrio esmerilado a nivel peribronquial de los lóbulos superiores. Persisten condensaciones atelectásicas en segmentos basales posteriores de ambos lóbulos inferiores, de similar tamaño que en estudio previo, agregándose ocupación mucosa de los bronquios de los lóbulos inferiores. Ha disminuido la cantidad de derrame pleural bilateral. Nódulos pulmonares bilaterales, sin cambios respecto a examen previo. Corazón de tamaño normal, no se observa derrame pericardico. Grandes vasos mediastínicos de trayecto y calibre normales. Leve ateromatosis cálcica aórtica Linfonodos mediastínicos de tamaño conservado. Esqueleto torácico con alteración difusa concordante con el diagnóstico de referencia. Fracturas costales con signos de consolidación en los arcos costales 6º a 9º izquierdos. Depresiones costales de los arcos anteriores de la 3º a la 6º a derecha, no visibles en exámen previo, sin signos de consolidación y fracturas antiguas de la 9 y 11 costillas derechas. Múltiples acuñamientos anteriores en cuerpos dorsales medios.
Impresión: Fracturas costales multiples bilaterales en contexto de hueso patológico, algunas recientes a derecha. Compromiso disuso del esqueleto toráxico concordante con su diagnóstico de base. Derrame pleural bilateral, menor que en examen previo. Condensaciones atelectásicas bibasales con ocupación mucosa de los bronquios basales del lóbulo inferior izquierdo.